TOMOGRAFÍA COMPUTADA DE TÓRAX

DESCRIPCIÓN DE HALLAZGOS:
Vía área central permeable. No se observa focos de condensación ni nódulos sospechosos. Nódulo pulmonar paracisural izquierdo con aspecto de linfonodo de 4 mm, estable desde el 2017. Nódulo calcificado benigno en LID. No se aprecian derrame pleural ni pericárdico. Corazón de tamaño normal. Calcificación en arterias coronarias. Grandes vasos mediastínicos de trayecto y calibre normales. Mínima ateromatosis aórtica y de vasos supraaórticos parcialmente calcificada. No se observan adenopatías mediastínicas. Hernia hiatal por deslizamiento. Esqueleto torácico sin lesiones traumáticas ni destructivas. Pequeña imagen nodular con densidad de partes blandas, de 10 mm en el subcutáneo de la pared torácica lateral derecha, de mayor tamaño que en estudio previo.

IMPRESIÓN DIAGNÓSTICA:
Examen sin evidencia de diseminación pulmonar. Ateromatosis aortocoronaria y de vasos supraaórticos. Pequeña hernia hiatal. Nódulo subcutáneo de la pared torácica derecha, que de estimarse necesario puede ser mejor cateterizado con ecografía Pudiera corresponder a un linfonodo.